Hallazgos:
Árbol tráqueo-bronquial principal permeable. Grandes vasos mediastínicos de trayecto y calibre normal. Tronco de arteria pulmonar de calibre normal, mide 27mm. Pulmones bien insuflados, sin imágenes de condensación. Finas bandas atelectásicas en lóbulo medio y lingula. Pequeña opacidad focal en vidrio esmerilado de 7 mm de diámetro en el segmento posterior del LSD, de bordes difuminados. No se observan signos de fibrosis pulmonar u otra enfermedad pulmonar difusa. Nódulo calcificado de 4 mm, en el segmento apicoposterior del LSI, benigno. No se observa derrame pleural. No se observa linfonodos mediastínicos aumentados de tamaño. Corazón de tamaño normal. Discreto engrosamiento pericárdico. Nódulo tiroideo izquierdo, calcificado, de 5 mm. Calcificaciones parietales del arco aortico y aorta descendente.

Impresión:
Pequeña opacidad focal en vidrio esmerilado de naturaleza indeterminada, posiblemente de origen inflamatorio. Ateromatosis calcica aortica.